Tomografía computada de tórax
Hallazgos: Vía aérea principal permeable. Leve enfisema paraseptal en lóbulos superiores. Retículo de distribución de predominio periférico y escaso peribroncovasculares, asociadas bronquiectasias por tracción bilaterales, sin cambios con respecto al estudio previo. Quistes subpleurales bilaterales, sin cambios. No se observan focos de condensación ni nódulos sospechosos. No se identifica derrame pleural ni pericárdico. Corazón de tamaño normal. Cambios postquirúrgicos de revascularización miocárdica. Calcificaciones coronarias. Grandes vasos mediastínicos de calibre normal. Ateromatosis aórtica y vasos supraaórticos. No se observan linfonodos mayores de 10 mm. No se identifican lesiones óseas de aspecto agresivo. Alambres metálicos de esternotomía en línea media. Tiroides aumentada de tamaño.
Impresión: Estabilidad de la enfermedad pulmonar intersticial con elementos de fibrosis, sin variación con respecto al estudio previo. Leve enfisema pulmonar. Ateromatosis aórtica, supraaórtica y coronaria. Bocio difuso.